Tomografía computada de tórax

Antecedentes clínicos:
Seguimiento de nódulo pulmonar visualizado en angioTAC de enero de 2019. Accidente vascular encefálico. Traqueostomía.

Descripción de hallazgos:
El nódulo pulmonar del lóbulo superior izquierdo se ha resuelto casi completamente. Actualmente se observa una opacidad irregular y leve retracción de la cisura a este nivel. Persiste el engrosamiento bronquial bilateral mayor en los lóbulos inferiores, especialmente a derecha. Extenso vidrio esmerilado con focos de relleno alveolar y opacidades nodulares centrolobulillares, similares al estudio previo. No se han agregado condensación o nódulos en las regiones anteriores o superiores. Superficies pleurales normales. Corazón y grandes vasos sin cambios. Linfonodos mediastínicos e hiliares de tamaño normal. Estructura ósea sin lesiones destructivas o infiltrativas.

Impresión diagnóstica:
Resolución casi completa del nódulo pulmonar superior izquierdo, compatible con una lesión inflamatoria. Extenso compromiso bronquial y alveolar posterior en los lóbulos inferiores, de aspecto inflamatorio, posiblemente relacionado a aspiración.